Tomografía computada de tórax

Descripción de hallazgos:
Aorta ascendente y cayado aórtico, de calibre normal, este último con algunas calcificaciones parietales, sin cambios. Diámetros de la raíz aórtica: Anillo: 22,6 mm. Senos: 31,7 mm. Unión seno tubular: 26,5 mm. Aorta ascendente tubular: 40,2 mm. Endoprótesis ubicada en aorta torácica descendente, presenta una estructura continua indemne, con un lumen efectivo permeable y sin variaciones de posición respecto a estudio previo. El lumen excluido del segmento aneurismático no muestra flujo tras la administración de medio de contraste y la aorta tratada presenta un diámetro máximo de 54 mm, incluyendo el lumen estudio, lo que representa estabilidad respecto a estudio previo. No se observan signos sugerentes de endofugas. Troncos supra aórticos permeables. Arteria pulmonar de calibre normal.. Corazón de tamaño normal. Prótesis valvular aórtica sin cambios. Ostium de arterias coronarias permeables. No se identifica derrame pleural. Pericardio sin alteraciones. No se observa linfonodos mediastínicos aumentados de tamaño. Árbol traqueo bronquial principal permeable. No se observan focos de condensación. Dos nódulos pulmonares sólidos, ubicados en el segmento medial del lóbulo medio, de hasta 5 mm, sin cambios. Discreto enfisema centrolobulillar de predominio de lóbulos superiores. Esqueleto óseo torácico sin lesiones traumáticas ni infiltrativas. Alambres de esternotomía indemnes.

Impresión:
Control de aneurisma aórtico torácico operado con endoprotesis, sin cambios significativos respecto a estudio previo. Dilatación de aorta ascendente con diámetro máximo 40 mm, estables. Nódulos pulmones de naturaleza indeterminada, estables. Ateromatosis aórtica y de troncos supra-aórticos.